INFORME DE TC DE TÓRAX
HALLAZGOS: Árbol traqueo-bronquial principal permeable. Bronquiectasias y bronquiolectasias por tracción, asociadas a opacidades reticulares y en vidrio esmerilado periféricas y peribroncovasculares bilaterales, de predominio basal; esto se acompaña de algunos focos de panal en la regiones anterolaterales de los lóbulos superiores y áreas de atrapamiento aéreo en al menos tres lóbulos. No se observa focos de condensación ni nódulos de carácter sospechoso No se observa derrame pleural. Corazón levemente aumentado de tamaño, a expensas del VI. Superficie pericárdica sin alteraciones. Aumento de tamaño del tronco de la arteria pulmonar, mide 37 mm. El resto de los principales vasos mediastínicos presentan trayecto y calibre conservados. Ateromatosis calcificada coronaria y aórtica. No se observan linfonodos mayores a 10 mm. En el esqueleto torácico no se observan lesiones óseas traumáticas ni destructivas. Espondilosis dorsal.
IMPRESIÓN: Enfermedad pulmonar intersticial fibrosante, con patrón no UIP. Entre las posibilidades diagnósticas considerar neumonía intersticial no específica (NSIP) y neumonitis por hipersensibilidad crónica. Signos de hipertensión pulmonar. Cardiomegalia. Ateromatosis coronaria y aórtica.